TOMOGRAFÍA COMPUTADA DE TÓRAX

HALLAZGOS:
Examen técnicamente adecuado, con buena opacificación de la arteria pulmonar y sus ramas. Se observa defecto de llene en arteria subsegmentaria basal derecha (imagen 191), compatible con trombo. Tronco de la arteria pulmonar de 21 mm de diámetro. Cámaras cardiacas de tamaño conservado, con relación VD/VI < 1. Grandes vasos mediastínicos sin alteraciones. No se observan linfonodos mediastínicos aumentados de tamaño. Superficies pleurales y pericardio sin alteraciones. Árbol traqueo-bronquial principal permeable. Traqueotomía a 50 mm de la carina. Atelectasias subsegmentarias y opacidades en vidrio esmerilado de predominio en segmentos posteriores bibasales. Enfisema centrolobulillar y paraseptal de predominio de lóbulos superiores. Nódulo de 5 mm en el lóbulo inferior derecho (imagen 126). El nódulo basal derecho es parcialmente evaluable en su tamaño por la atelectasia pulmonar adyacente. Esqueleto torácico sin lesiones traumáticas ni infiltrativas evidentes.

IMPRESIÓN:
Tromboembolismo pulmonar en rama subsegmentaria basal derecha. Enfisema pulmonar. Atelectasias bibasales. Nódulo basal posterior derecho.